Tomografía computada de tórax

Descripción de hallazgos:
Árbol traqueo-bronquial principal permeable. Pulmones sin imágenes de condensación. La pequeña opacidad nodular en vidrio esmerilado del LID de 7mm, persiste de similares características, mide 7 mm (imagen 206). No han aparecido nuevos nódulos de carácter sospechoso. Superficies pleurales y pericardio sin alteraciones. Corazón de tamaño normal. Grandes vasos mediastínicos de trayecto y calibre normales. Arterias bronquiales dilatadas con origen en aorta descendente proximal y arco aórtico. No se observa linfonodos mediastínicos aumentados de tamaño. Esqueleto torácico sin lesiones traumáticas ni infiltrativas evidentes. Foco de enostosis en el 7° arco costal derecho y en cabeza humeral izquierda. Nódulo de 30 mm en el plano dermo-epidérmico dorsal derecho sin cambios. Tejido tímico en el mediastino anterior de aspecto hiperplásico , sin variación significativa. Leve dilatación esofágica.

Impresión:
Nódulo persistente en vidrio esmerilado en LID, estable. Dilatación de arterias bronquiales. Resto sin cambios.